Descripción de hallazgos: Extenso derrame pleural derecho. Atelectasia pasiva del parénquima pulmonar del lóbulo inferior derecho adyacente al derrame. Arbol tráqueo bronquial principal permeable. Banda atelectásica en el lóbulo inferior izquierdo. Cámaras cardíacas de tamaño dentro de rangos normales.